Tomografía computada de tórax

Descripción de hallazgos:
Árbol tráqueo bronquial principal permeable. Pulmones adecuadamente insuflados. No se observan focos de condensación ni nódulos. Tenues opacidades en vidrio esmerilado confluentes en ambos lóbulos superiores, no presentes en estudio previo. Han desaparecido las opacidades centro lobulillares del segmento posterior del lóbulo superior derecho. Algunas opacidades reticulares de la periferia del segmento apical del lóbulo superior derecho, inespecificas. Superficies pleurales y pericardio sin alteraciones. Grandes vasos mediastínicos de calibre y trayecto conservado. Corazón de tamaño normal. Reservorio de quimioterapia en tejido subcutáneo del hemotórax derecho en región antero superior con catéter venoso central con extremo distal en vena cava superior. Linfonodo aislado en región pre vascular anterior a la arteria subclavia izquierda que mide hasta 10 mm, sin cambios , el resto de los linfonodos mediastínicos se observan de tamaño conservado. Pequeña fractura de aspecto antiguo del arco anterior de las costillas 5ta y 6ta a izquierda, sin cambios.

Impresión:
Opacidades en vidrio esmerilado en ambos lóbulos superiores, en el contexto plantean infección por germen oportunista versus reacción a fármacos. Adenopatía mediastínica estable, regresión del resto de las adenopatías descritas en examen previo.